Informe de TC de tórax
Descripción de hallazgos: Árbol tráqueo-bronquial principal permeable. No se observan focos de condensación. No se observan nódulos sospechosos. Corazón de tamaño normal. Grandes vasos mediastínicos de calibre y trayecto conservados. No se observa derrame pericárdico. No se observa engrosamientos ni derrame pleural. No se observan linfonodos mediastínicos o hiliares aumentados de tamaño. Esqueleto torácico sin evidencias de lesión ósea traumática ni destructiva. Lesión lítica de aspecto no agresivo en el cuerpo de T4.
Impresión: Examen sin evidencias de diseminación torácica.